TC de tórax

Hallazgos:
Examen con buena opacificación de la arteria pulmonar y sus ramas. Presenta artefacto de movimiento lo que disminuye la calidad del estudio. No se observan defectos de llene en el árbol arterial pulmonar compatibles con trombos. Tronco de la arteria pulmonar de 26 mm de diámetro. Corazón aumentado de tamaño, con relación VD/VI < 1. No se observa derrame pericárdico Grandes vasos mediastínicos sin alteraciones. Ateromatosis aortocoronaria. No se observan linfonodos mediastínicos aumentados de tamaño. Tráquea y bronquios fuentes permeables. Engrosamiento septal liso de predominio apical bilateral. No observo focos de condensación. Derrame pleural bilateral con densidad líquida moderado a derecha y leve a izquierda, con lóculo apical y pequeños lóculos (3) en la cisura oblicua izquierda, en mayor mide 23 x 19 x 33 mm. Atelectasias pasivas de los segmentos basales posteriores de ambos lóbulos inferiores. Esqueleto torácico sin lesiones.

Impresión:
Examen sin evidencias de tromboembolismo pulmonar. Algunos signos de edema pulmonar. Derrame pleural bilateral, moderada derecha y leve izquierda. Cardiomegalia. Ateromatosis aortocoronaria.